Informe de TC de tórax
Hallazgos: Traquea y bronquios principales permeables. Las opacidades pleuropulmonares periféricas en ambos lobulos superiores y los signos de fibrosis difusa caracterizada por opacidades reticulares con bronquiectasias y bronquiolectasias por tracción no presentan cambios Areas de atenuación en vidrio esmerilado en lóbulos inferiores, sin cambios. Corazón de tamaño normal. Pericardio sin alteraciones Grandes vasos mediastínicos de calibre normales. Placas de ateroma calcificadas aortocoronarias y de troncos supra aórticos. No se observa linfonodos mediastínicos mayores de 10 mm. Acuñamiento de D7, sin cambios. Cambios degenerativos de columna dorsal.
Impresión: Enfermedad pulmonar difusa fibrosante estable. Las opacidades pleuropulmonares de los lobulos superiores son sugerentes de fibroelastosis pleuropulmonar.